Tomografía computada de tórax

Descripción de hallazgos:
Vía aérea principal permeable. No se observa focos de condensación. Tenue opacidad en vidrio esmerilado en el segmento posterior del LSD. Persiste tenue opacidad en LM, de significativa menor cuantía. No se identifica nódulos pulmonares sospechosos. Pequeño nódulo de 4 mm en el segmento posterior del LSD, sin cambios. Mínimo enfisema pulmonar. No se observa derrame pleural. Grandes vasos mediastínicos permeables y de calibre normal. Placas de ateroma parcialmente calcificadas de la aorta y de las arterias coronarias, algunas de superficie irregular en el arco aórtico. Corazón de tamaño normal. Pericardio sin alteraciones. Pequeña calcificación de la válvula aórtica. Linfonodos mediastínicos de tamaño normal. Esófago - entero anastomosis, ascendida al tórax. Reservorio de quimioterapia en plano subcutáneo de la pared torácica pectoral derecha, con extremo distal del catéter en vena cava superior. Espondilosis dorsal. No se observa lesiones óseas destructivas.

Impresión:
Sin evidencias de diseminación secundaria. Opacidad en vidrio esmerilado del LSD, de aspecto inflamatorio y disminución significativa de las opacidades del LM. Ateromatosis aortocoronaria.